TOMOGRAFÍA COMPUTADA DE TÓRAX

HALLAZGOS:
Examen limitado por movimientos respiratorios. Árbol traqueo-bronquial principal permeable. Pulmones hipoinsuflados, con finas bandas atelectásicas bibasales. No se observan imágenes de condensación ni nódulos sospechosos. Nódulo calcificado de 4 mm basal izquierdo. Superficies pleurales y pericardio sin alteraciones. Corazón de tamaño normal. Grandes vasos mediastínicos de trayecto y calibre normales. No se observan linfonodos mediastínicos aumentados de tamaño. Esqueleto torácico sin lesiones traumáticas ni infiltrativas evidentes.

IMPRESIÓN DIAGNÓSTICA:
Examen sin hallazgos patológicos significativos. Leve aumento de tamaño de cavidades cardiacas.